Hallazgos:
Artefacto de movimiento respiratorio y cardíaco, que degrada la calidad del estudio. Defectos de lleno y dilatación en ramas arteriales pulmonares para los segmentos anterior de lóbulo superior derecho, basales del lóbulo inferior derecho, rama lobar superior izquierda,con extensión ramas segmentarias y en rama segmentaria basal posterior izquierda con extensión ramas subsegmentarias compatible con trombos. Tronco de la arteria pulmonar de calibre normal. Cámaras cardíacas de tamaño conservado. Linfonodos mediastínicos de tamaño normal. Vía aérea principal permeable. Foco de relleno alveolar periférico de base pleural en el lóbulo inferior izquierdo, con centro hipodenso y pequeñas imágenes nodulares periféricas de relleno alveolar, con halo en vidrio esmerilado. Atelectasias subsegmentarias bibasales. Derrame pleural laminar izquierdo. Sonda enteral avanzada a abdomen. Algunos nódulos pulmonares de hasta 9 mm. Esqueleto torácico sin lesiones destructivas.

Impresión diagnóstica:
Tromboembolismo pulmonar bilateral segmentario y subsegmentario de aspecto reciente, sin signos de sobrecarga ventricular derecha . Áreas de relleno alveolar bilaterales que pueden corresponder a infarto - hemorragia pulmonar. Derrame pleural laminar izquierdo. Nódulos pulmonares bilaterales de naturaleza indeterminada, pudieran corresponder a implantes secundarios.